TC DE TÓRAX

HALLAZGOS:
Tráquea y bronquios principales permeables. No se observan focos de condensación ni nódulos pulmonares. Opacidades lineales basales posteriores de aspecto atelectásico. Ateromatosis aórtica. Dilatación del cayado y la aorta descendente. El mayor diámetro aórtico es de 4.3 cm y se alcanza en la región posterior del cayado aórtico. El máximo diámetro de la aorta descendente es de 3.7 cm. La aorta ascendente mide 3.8 cm. Ateromatosis en el tronco arterial común braquio cefálico derecho y carótida, sin estenosis significativa. Corazón de tamaño normal. No se observan linfonodos hiliares o mediastínicos aumentados de tamaño.

IMPRESIÓN DIAGNÓSTICA:
Linfoma no Hodgkin. Examen sin hallazgos sugerentes de compromiso torácico. Ateromatosis aórtica con dilatación de cayado y aorta descendente.